Tomografía computada de tórax
Antecedentes clínicos: Tumor maligno del recto, tumor metacrónico en ciego. Se compara con examen de 2013.
Hallazgos: Vía aérea principal permeable. Leve dilatación bronquiolar en los lóbulos inferiores. No se observa focos de condensación ni nódulos pulmonares. No se identifica derrame pleural. Grandes vasos mediastínicos permeables y de calibre normal, con algunas placas de ateroma calcificadas parietales aórticas. Vena cava superior izquierda persistente drenando al seno coronario, como variante anatómica. Vena innominada presente. Reservorio de quimioterapia en región pectoral derecha, con extremo distal de catéter en aurícula derecha. Corazón de tamaño conservado. No se observa derrame pericárdico. No se identifican adenopatías. Bocio leve y algunos nódulos tiroideos bilaterales. Esqueleto torácico sin lesiones destructivas.
Impresión: Sin evidencias de diseminación secundaria. Escasas bronquiectasias bibasales. Ateromatosis aórtica. Bocio leve y nódulos tiroideos. Vena cava superior izquierda persistente, como variante anatómica.